Informe de TC de tórax
Hallazgos: Examen técnicamente adecuado, con buena opacificación de la arteria pulmonar y sus ramas. No se observan defectos de llene en el árbol arterial pulmonar compatibles con trombos. Tronco de la arteria pulmonar aumentado de calibre mide 38 mm de diámetro. Resto de los grandes vasos mediastínicos de trayecto y calibre conservados. Mínima ateromatosis cálcica aortica. Cámaras cardiacas de tamaño conservado, con relación VD/VI < 1. No se observan linfonodos mediastínicos aumentados de tamaño. Adenopatías hiliares bilaterales de hasta 12 mm. No se observa derrame pleural ni pericárdico significativos. Árbol traqueo-bronquial principal permeable. Leve engrosamiento bronquial bilateral en ambos lóbulos inferiores. Moderado enfisema centrolobulillar y paraseptal bilateral de predominio en lóbulos superiores. Opacidades reticulares periféricas bilaterales de predominio basal, asociadas a bronquiectasias y bronquiolectasias por tracción, con incipiente panalización en el aspecto posterior de los lóbulos inferiores, principalmente a derecha. Las alteraciones descritas presentan un patrón de distribución heterogénea. Opacidad nodular en vidrio esmerilado en la periferia de la língula inferior que mide aproximadamente 17 mm de diámetro mayor. No se observa imágenes de condensación ni atrapamiento aéreo. Fractura por acuñamiento del cuerpo vertebral de T8, sin compromiso del muro posterior, de aspecto antiguo. Signos de daño hepático crónico caracterizados por aumento relativo de tamaño del caudado y segmentos laterales izquierdos. Bazo aumentado de tamaño, mide aproximadamente 13 cm de longitud.
Impresión diagnóstica: Examen sin evidencias de tromboembolismo pulmonar. Enfermedad pulmonar intersticial difusa, con signos de fibrosis, compatible con patrón UIP. Moderado enfisema pulmonar. Signos inflamatorios bronquiales y adenopaías hiliares, posiblemente reactivas.. Opacidad nodular en vidrio esmerilado en língula, posiblemente de naturaleza inflamatoria-infecciosa. Debido a antecedentes clínicos se sugiere controlar. Aumento del calibre del tronco de la arteria pulmonar, signo sugerente de hipertensión pulmonar.. Fractura por acuñamiento de T8. Daño hepático crónico asociado a hipertensión portal, caracterizados por esplenomegalia.